Informe de TC de tórax
Descripción de hallazgos: Vía aérea principal permeable. Enfermedad pulmonar difusa extensa caracterizada por bronquiectasias por tracción en las regiones medias y superiores, algunas bronquiolectasias por tracción subpleurales bibasales y engrosamiento septal interlobulillar. No se observa panalización. En este control destaca extenso vidrio esmerilado parcheado principalmente peribroncovascular en regiones medias y superiores de ambos pulmones, de un patrón en "empedrado" sobre el engrosamiento septal y con algunos pequeños focos de condensación también peribroncovasculares en los lóbulos superiores. Derrame pleural laminar bilateral. Grandes vasos mediastínicos de calibre normal. Calcificaciones parietales aórticas. Corazón de tamaño normal, no se observa derrame pericárdico. Calcificaciones coronarias. Linfonodos mediastínicos menores de 10 mm. Acuñamiento del cuerpo vertebral T8, no presente en examen anterior. Sin lesiones óseas de aspecto agresivo.
Impresión: Enfermedad pulmonar difusa fibrosante con patrón no UIP, el vidrio esmerilado y las condensaciones pueden reflejar exacerbación o infección sobreagregada. Ateromatosis aortocoronaria. Derrame pleural laminar bilateral. Acuñamiento vertebral dorsal medio.